Informe de TC de tórax
Hallazgos: Árbol tráqueo-bronquial principal permeable. Grandes vasos mediastínicos de trayecto y calibre normal. Pulmones bien insuflados, sin sombras de condensación ni nódulos. No se observa derrame pleural. Nódulo de aproximadamente 1 cm de diámetro adyacente al esófago proximal a derecha Corazón de tamaño normal.
Impresión diagnóstica: Adenopatia paraesofagica